Informe de TC de tórax
Hallazgos: Vía aérea principal permeable, con engrosamiento de las paredes bronquiales bilateral, mayor en los lóbulos inferiores. Dilatación bronquial cilíndrica leve en el LII y disminución de volumen de este lóbulo, sin cambios al comparar con examen anterior. Pequeño divertículo traqueal. No se observan focos de condensación ni nódulos pulmonares sospechosos. No se observa derrame pleural. Grandes vasos mediastínicos de calibre conservado, con algunas placas de ateroma calcificadas parietales aórticas. Corazón de tamaño normal. Calcificaciones en arterias coronarias. Algunos linfonodos mediastínicos menores de 10 mm.
Impresión: Examen sin evidencias de diseminación intratorácica. Ateromatosis cálcica aórtica y de arterias coronarias.